Tomografía computada de tórax
Descripción de hallazgos: Vía aérea principal permeable. No se identifica focos de condensación ni nódulos sospechosos. Retículo subpleural con algunas bronquiolectasias en el lóbulo medio y en menor medida en la língula inferior. Tenues opacidades en vidrio esmerilado predominantemente en lóbulo inferior y segmento posterior de lóbulo superior derecho, peribroncovasculares. Leve enfisema centroacinar en lóbulos superiores. Pequeñas calcificaciones pleurales bilaterales. No se observa derrame pleural. Corazón de tamaño conservado. Pericardio sin alteraciones. Calcificaciones coronarias puntiformes. Marcapasos en región pectoral izquierda, con extremo distal de electrodo en tercio apical del VD. Grandes vasos mediastínicos de calibre y trayecto conservados. Escasas placas ateromatosas parcialmente calcificadas en arco y aorta descendente. No se identifica linfonodos mediastínicos mayores de 10 mm. Esqueleto torácico sin lesiones agresivas. Acentuada espondilosis y osteocondrosis dorsal. Nódulos hipodensos tiroideos bilaterales.
Impresión: Examen sin evidencia de diseminación torácica de primario conocido. Leve enfisema pulmonar. Mínimos cambios fibróticos pulmonares bibasales. Tenue vidrio esmerilado bibasal, inespecífico, pudiera ser de origen inflamatorio o estar en contexto de enfermedad pulmonar difusa. Ateromatosis aórtica y coronaria. Nódulos tiroideos.